TC de tórax

Hallazgos:
Árbol traqueo bronquial principal permeable. No se observa focos de condensación. Nódulo de 5 mm en el segmento basal lateral del lóbulo inferior derecho (imagen 198), sin cambios. Persisten micronódulos calcificados de predominio periférico y basal, sin cambios significativos con respecto a estudio previo. Bandas parenquimatosas retráctiles en las bases pulmonares, sin cambios. No se observa derrame pleural. Corazón de tamaño normal. No se observa derrame pericárdico. Grandes vasos mediastínicos de calibre y trayecto normales. Placas de ateroma calcificadas aórticas, de arterias coronarias y de vasos supraaórticos. No se observa linfonodos mediastínicos aumentados de tamaño. Esqueleto torácico sin lesiones infiltrativas evidentes. Discreta disminución de altura de la plataforma superior de T12. Reservorio de quimioterapia, subcutáneo en pared torácica superior derecha, con su extremo distal en la vena cava superior, sin cambios.

Impresión diagnóstica:
Nódulo pulmonar derecho, estable, de naturaleza indeterminada. Resto del estudio sin cambios significativos.